TC de tórax
Hallazgos: Examen técnicamente adecuado, con buena opacificación de la arteria pulmonar y sus ramas. No se observan defectos de llene en el árbol arterial pulmonar compatibles con trombos. Tronco de la arteria pulmonar de 31 mm de diámetro. Cámaras cardiacas de tamaño conservado, con relación VD/VI < 1. No se identifica derrame pericárdico. Calcificación de vasos coronarios. Grandes vasos mediastínicos permeables. Ateromatosis aórtica y de vasos supraaórticos. Adenopatías paratraqueal derecha con centro hipodenso de 30 mm, subcarinales de hasta 20 mm e hiliar derecha de 10 mm. Vía aérea principal permeable, con algunas secreciones traqueales y en bronquio principal derecho. Masa cavitada con densidad de partes blandas, heterogénea con halo de vidrio esmerilado en el lóbulo superior derecho, de aproximadamente 70 x 79 x 65 mm en los ejes transverso, anteroposterior y cefalocaudal, respectivamente. Hacia lateral invade la pleura parietal y el tejido adiposo extrapleural adyacente. Hacia medial contacta las estructuras broncovasculares del lóbulo superior. Múltiples nódulos sólidos bilaterales, los de mayor tamaño en los segmentos ápico-posterior del LSI de 8 mm (imagen 67) y basal posterior del LID de 15 mm (imagen 174). Opacidades reticulares, focos de vidrio esmerilado, bronquiectasias y bronquiolectasias bilaterales, de distribución periférica y, en menor medida, peribroncovascular, con discreto predominio anterior. Algunos quistes bilaterales de hasta 12 mm. Nódulos pleurales a derecha, el de mayor tamaño de aproximadamente 35 mm, el cual invade del tejido adiposo extrapleural y determina lisis del 7º arco costal ipsilateral en su aspecto posterior. Derrame pleural laminar bilateral. Lesión osteolítica de la glenoides izquierda. Fractura por aplastamiento del 8º cuerpo vertebral. Pequeño foco enostosis en el 6º arco costal anterolateral izquierdo. Signos de hepático crónico, caracterizados por contorno nodular, prominencia cisural e hipertrofia relativa del lóbulo izquierdo. Divertículos colónicos no complicados.
Impresión: Examen sin evidencias de tromboembolismo pulmonar. Masa pulmonar de aspecto neoplásico en el lóbulo superior derecho, con invasión de la pleura parietal y tejido adiposo extrapleural. Signos de enfermedad pulmonar intersticial difusa fibrosante, según lo descrito. Nódulos pulmonares bilaterales, indeterminados. Nódulos pleurales derechos, de aspecto neoplásico secundario, con lisis del 7º arco costal derecho asociada. Foco de osteolisis de la glenoides izqueirda. Adenopatías mediastínicas e hiliares derechas. Derrame pleural laminar bilateral. Leve dilatación del tronco de la arteria pulmonar. Fractura por aplastamiento del 8º cuerpo vertebral, con fragmento posterior desplazado al canal medular. Ateromatosis aortocoronaria y de vasos supraaórticos. Signos de daño hepático crónico. Divertículos colónicos no complicados.